TC de tórax
Descripción de hallazgos: Pulmones poco insuflados, lo que limita la interpretación. En éstas condiciones se observa tráquea y bronquios principales permeables, gruesas bandas atelectásicas en ambos lóbulos inferiores. No hay derrames pleurales ni pericárdico. Corazón aumentado de tamaño, marcapasos en pared torácica superior izquierda con extremo de electrodos en aurícula y ventrículo derechos. ganglio calcificado en región subcarinal. No hay derrame pleural ni pericárdico. Calcificaciones aórticas y coronarias. dilatación hasta 42 mm de la aorta ascendente.
Impresión: Cardiomegalia. Atelectasia bibasal. Ateromatosis aortocoronaria. dilatación de aorta ascendente.